Descripción de hallazgos:
Árbol tráqueo-bronquial principal permeable. Pulmones bien insuflados. Extensa condensación pulmonar derecha, que compromete los segmentos apicales y posteriores del lóbulo superior y todos los segmentos del lóbulo inferior ipsilateral, asociado a adenopatías hiliares derechas de hasta 23 mm de diámetro menor. No se observan cavitaciones asociadas. Leve derrame pleural derecho. Linfonodos mediastínicos aumentados en número. Se identifican linfonodos de 10 mm, en región pretraqueal y subcarinal. Grandes vasos mediastínicos de trayecto y calibre normal. Corazón de tamaño normal.

Impresión:
Extenso foco de condensación derecho con compromiso parcial del LSD y total del LID. Leve derrame pleural derecho. Voluminosas adenopatías hiliares derecha y mediastínicas.